TOMOGRAFÍA COMPUTADA DE TÓRAX
HALLAZGOS: Árbol traqueo-bronquial principal permeable. Impactaciones mucosas en lóbulo inferior izquierdo. No se observa imágenes de condensación ni nódulos sospechosos mayores de 5 mm. Leve enfisema paraseptal. Superficies pleurales sin alteraciones. Corazón de tamaño normal. Pericardio fino. Grandes vasos mediastínicos de trayecto y calibre normales. Origen común de tronco braquiocefálico derecho y ACC izquierda como variante. Finas placas de ateroma aórticas. A nivel del istmo aórtico se identifica una dilatación aneurismática de hasta 32 mm, sin signos de complicación. No se observan linfonodos mediastínicos aumentados de tamaño. Calcificaciones mamarias bilaterales. Esqueleto torácico sin lesiones de aspecto agresivo.
IMPRESIÓN: Leve enfisema pulmonar. Dilatación aneurismática del istmo aórtico. Ateromatosis aórtica.